Tomografía computada de tórax

Hallazgos:
Árbol traqueo-bronquial principal permeable. Pulmones sin imágenes de condensación ni nódulos. Bandas atelectásicas en lóbulo medio y lóbulos inferiores. Ascenso diafragmático derecho. Superficies pleurales y pericardio sin alteraciones. Corazón de tamaño normal. Grandes vasos mediastínicos de trayecto y calibre normales. Adenopatías de hasta 6 mm de diámetro menor en las cadenas mamarias internas y diafragmáticas anteriores derechas. Esqueleto torácico sin lesiones traumáticas ni destructivas. Sonda de alimentación con extremo distal en yeyuno proximal.

Impresión:
Pequeñas adenopatías diafragmáticas anteriores derechas y en cadenas mamarias internas.